TC de tórax
Hallazgos: Árbol traqueo-bronquial principal permeable. Bronquiectasias cilíndricas en los lóbulos inferiores y, en menor medida, en el lóbulo medio. Bronquiectasias quísticas aisladas en el segmento superior del lóbulo inferior izquierdo. Pulmones sin imágenes de condensación, se observas dos nódulos en el segmento apicoposterior del LSI, uno sólido de 6 mm (imágen 85), uno subsólido de 4 mm (imagen 93). Otros pequeños nódulos bilaterales no mayores de 4 mm. En el segmento superior del LID se observan nódulos calcificados, el mayor de 4 mm (imagen 124), benignos. Opacidad nodular en vidrio esmerilado periférica, con leve dilatación bronquiolar, en el segmento superior del lóbulo inferior izquierdo, de aproximadamente 11 mm. Quiste pulmonar de 10 mm en el segmento lateral del LM. Tenues opacidades en vidrio esmerilado de distribución parcheada bilaterales y algunas imágenes irregulares subpleurales en los lóbulos superiores. Superficies pleurales y pericardio sin alteraciones. Corazón de tamaño normal. Grandes vasos mediastínicos de calibre y trayecto normal. Linfonodo subaórtico de 11 mm y linfonodos hiliares bilaterales levemente aumentados de tamaño hasta 9 mm. Espondilosis dorsal multisegmentaria. Esqueleto torácico sin lesiones traumáticas ni infilitrativas.
Impresión: Opacidad pulmonar focal subsólida en el lóbulo inferior izquierdo, que se sugiere controlar en 3 meses. Nódulos pulmonares bilaterales de naturaleza indeterminada. Tenue vidrio esmerilado bilateral, que puede ser de origen inflamatorio o traducir neumonía descamativa. Bronquiectasias bilaterales. Adenopatías mediastínicas e hiliares bilaterales.